Tomografía computada de tórax

Hallazgos:
Árbol tráqueo-bronquial principal permeable. Grandes vasos mediastínicos de trayecto normal. Tronco de la arteria pulmonar y arterias bronquiales aumentadas de calibre, mide 32 mm. Infiltrados intersticiales reticulares periféricos bilaterales, homogéneo, con tenue aumento de densidad en vidrio esmerilado y bronquiectasias por tracción. No se observan imágenes de condensación ni nódulos mayores de 3 mm. No se observa derrame pleural. Linfonodos mediastínicas aumentadas de tamaño, hasta 15 mm. Corazón de tamaño límite superior. Leve cantidad de líquido pericárdico. Calcificaciones parietales aorticas.

Impresión:
Hallazgos compatibles con enfermedad pulmonar intersticial fibrosa, sin características típicas de UIP. Linfonodos mediastínicos aumentados de tamaño, posiblemente en el contexto de su enfermedad intersticial. Aumento de calibre del tronco de la arteria pulmonar. Ateromatosis calcica aortica.